Tomografía computada de tórax
Descripción de hallazgos: Tráquea y principales bronquios permeables. Numerosos nódulos pulmonares bilaterales, los de mayor tamaño corresponden a un nódulo periférico en segmento posterior del lóbulo superior derecho, el cual mide 28 mm (imagen 72) y nódulo de 27 mm en la língula (imagen 109). Atelectasia cicatricial parcial del lóbulo inferior derecho, bandas atelectásicas en el lóbulo medio. Leve cantidad secreciones adosadas a la pared inferolateral derecha de la tráquea. Derrame pleural bilateral de leve cuantía. Adenopatías mediastínicas paratraqueales, adenopatías infiltrativas en el hilio pulmonar izquierdo, que determinan estenosis de la rama de arteria pulmonar para lóbulo inferior izquierdo. Calcificación del arco aórtico y arterias coronarias. Corazón de tamaño normal, leve derrame pericárdico.
Impresión: Enfermedad neoplásica diseminada, múltiples implantes pulmonares bilaterales, y extenso compromiso de ganglios mediastínicos en hilios pulmonares. En hilio pulmonar izquierdo un conglomerado de adenopatías provoca estenosis significativa de arteria pulmonar. Derrame pleural bilateral. Ateromatosis aórtica y coronaria.